INFORME DE TC DE TÓRAX
DESCRIPCIÓN DE HALLAZGOS: Vía aérea principal permeable. Ha disminuido significativamente el compromiso alveolar bilateral multifocal, persistiendo algunas áreas de opacidades en vidrio esmerilado bilaterales de predominio central. Focos de condensación periféricos en el lóbulo superior izquierdo y algunos nódulos pulmonares bilaterales de hasta 11 mm, la mayoría cavitados y de leve menor tamaño. No han aparecido nuevas lesiones. No se observa derrame pleural. Grandes vasos mediastínicos de trayecto y calibre conservados. Corazón de tamaño normal. Linfonodos mediastínicos de tamaño normal.
IMPRESIÓN: Control de aspergilosis pulmonar, con significativa disminución del compromiso alveolar bilateral y leve menor tamaño de los focos de condensación y nódulos pulmonares cavitados descritos.